TOMOGRAFÍA COMPUTADA DE TÓRAX
HALLAZGOS: Árbol traqueo-bronquial principal permeable. Pulmones adecuadamente insuflados, sin imágenes de condensación. Se identifican 4 nódulos pulmonares a derecha ubicados en el segmento anterior del lóbulo superior de 5.5 mm (imagen 120), segmento lateral del lóbulo medio de 7 mm (imagen 162), segmento basal posterior del lóbulo inferior de 4 mm (imagen 155) y nódulo subpleural de 5 mm en el segmento lateral del lóbulo medio (imagen 202). A izquierda se identifican tres nódulos pulmonares en el lóbulo inferior izquierdo de 2, 3 y 6 mm (imágenes 222, 218 y 146 respectivamente) y dos nódulos subpleurales de 4 mm. Nódulo poligonal en la cisura mayor derecha y nódulos pulmonares calcificados de hasta 3, 5 mm, benignos. Superficies pleurales y pericardio sin alteraciones. Corazón de tamaño normal. Grandes vasos mediastínicos de trayecto y calibre normales. No se observa linfonodos mediastínicos aumentados de tamaño. Esqueleto torácico sin lesiones traumáticas ni infiltrativas evidentes.
IMPRESIÓN DIAGNÓSTICA: Nódulos pulmonares bilaterales, de naturaleza indeterminada.